Descripción de hallazgos: Examen técnicamente adecuado, con buena opacificación de la arteria pulmonar y sus ramas. No se observan defectos de llene en el árbol arterial pulmonar compatibles con trombos. Tronco de la arteria pulmonar de 26 mm de diámetro. Cámaras cardiacas de tamaño conservado, con relación VD/VI < 1. Grandes vasos mediastínicos sin alteraciones. Catéter venoso subclavio derecho con extremo distal insinuado en la aurícula derecha. No se observan linfonodos mediastínicos aumentados de tamaño. Han disminuido significativamente de tamaño las adenopatías retro pectorales bilaterales y axilares respecto al estudio previo. Actualmente no se identifican adenopatías por criterios de tamaño. Superficies pleurales y pericardio sin alteraciones. Árbol traqueo-bronquial principal permeable. Pulmones sin imágenes de condensación ni nódulos sospechosos. Esqueleto torácico sin lesiones.
Impresión diagnóstica: Examen sin evidencias de tromboembolismo pulmonar. Disminución significativa de las adenopatías retropectorales y axilares.